Tomografía computada de tórax
Descripción de hallazgos: Árbol traqueo-bronquial principal permeable. No han aparecido focos de condensación, vidrio esmerilado ni nódulos pulmonares. No se observa signos de enfermedad pulmonar intersticial. Atelectasias subsegmentarias en ambas bases y língula. Superficies pleurales y pericardio sin alteraciones. Corazón de tamaño normal. Grandes vasos mediastínicos de calibre normal. No se observan linfonodos mediastínicos aumentados de tamaño. Esqueleto torácico sin lesiones. Colelitiasis y dilatación de la pelvis renal izquierda, descritas en examen de abdomen previo.
Impresión diagnóstica: Sin hallazgos de significado patológico en el tórax.